Hallazgos:
Árbol tráqueo-bronquial principal permeable. Grandes vasos mediastínicos de trayecto y calibre normal. No se observan imágenes de condensación ni nódulos pulmonar de aspecto sospechoso. Imágenes de retículo bibasal secundaria a hipoventilación. No se observa derrame pleural. No se observa linfonodos mediastínicos aumentados de tamaño. Corazón de tamaño normal. Esqueleto óseo sin lesiones traumáticas ni agresivas evidentes. Acentuados cambios degenerativos multisegmentarios y osteopenia difusa.

Impresión:
Examen sin evidencias de lesión traumática.